TC de tórax

Hallazgos:
Se obtuvo buena representación del tronco y las ramas de la arteria pulmonar. No se observan defectos de llenado sugerentes de trombos. Calibre del tronco de la arteria pulmonar alcanza 2,0 cm. La relación entre el diámetro del ventrículo derecho y el ventrículo izquierdo es menor a 1. No se observa derrame pericárdico ni derrame pleural. El calibre de las arterias bronquiales se encuentra dentro de lo normal. En el parénquima pulmonar se observa pequeña zona de relleno alveolar en el segmento superior del lóbulo inferior izquierdo, asociado a múltiples imágenes centrolobulillares difusas de distribución central, algunas en árbol en brote, con zonas de atenuación en vidrio esmerilado, que podría estar en contexto de bronquiolitis infecciosa. Leve neumomediastino superior en contexto de paciente postoperada. No se observan adenopatias mediastínicas.

Impresión:
Examen negativo para TEP. Hallazgos a nivel del parénquima pulmonar pueden estar en contexto de pequeño foco de relleno alveolar del segmento superior del lóbulo inferior izquierdo, asociado a una bronquiolitis infecciosa, considerar como diagnostico TBC.